INFORME DE TC DE TÓRAX

HALLAZGOS:
Se compara con TAC previo. Los pequeños nódulos pulmonares no han variado de tamaño. No han aparecido nuevas lesiones. El árbol tráqueo bronquial principal se observa permeable. Las estructuras vasculares mediastínicas no presentan alteraciones salvo algunas placas calcificadas en sus paredes. No observo linfonodos mediastínicos aumentados de tamaño. No se observa derrame pleural.

IMPRESIÓN:
Nódulos pulmonares en control, estables en tamaño.